TOMOGRAFÍA COMPUTADA DE TÓRAX
HALLAZGOS: Examen técnicamente adecuado, con buena opacificación de la arteria pulmonar y sus ramas. No se observan defectos de llene en el árbol arterial pulmonar compatibles con trombos. Vía aérea principal permeable. Leve enfisema paraseptal y centroacinar. Opacidades de vidrio esmerilado y aislados focos de relleno alveolar bilaterales, algunos de morfología redondeada, que comprometen todos los lóbulos pulmonares, de distribución periférica y peribroncovascular, con algunos signos de organización. No se observa derrame pleural ni neumotórax. Grandes vasos mediastínicos de calibre normal. El tronco de la arteria pulmonar mide 28 mm. Ateromatosis aórtica. Corazón de tamaño normal. No se observa derrame pericárdico. Ateromatosis coronaria. No se identifican linfonodos mayores de 10 mm. Linfonodos hiliares izquierdos calcificados. No se aprecian lesiones óseas de carácter agresivo. Nódulos tiroideos en el lóbulo derecho de hasta 11 mm. Leve engrosamiento parietal esofágico del tercio inferior. Esteatosis hepática. Colecistolitiasis.
IMPRESIÓN: Examen sin evidencia de tromboembolismo pulmonar. Neumonía multifocal, con patrón altamente sugerente de COVID-19, con algunos signos de organización. Leve enfisema pulmonar. Ateromatosis aortocoronaria. Nódulos tiroideos. Se sugiere control ecográfico. Leve engrosamiento parietal esofágico distal, de naturaleza indeterminada. Esteatosis hepática. Colecistolitiasis.